Hallazgos:
Vía aérea central permeable. No se observa focos de condensación ni nódulos sospechosos. Superficies pleurales sin alteraciones. Corazón de tamaño normal. No se observa derrame pericárdico. Grandes vasos mediastínicos de trayecto y calibre normales. No se observa adenopatías mediastínicas, hiliares ni axilares. Reservorio de quimioterapia en el tejido celular subcutáneo de la región pectoral derecha con extremo distal en vena cava superior. No se observa lesiones óseas destructivas.

Impresión diagnóstica:
Sin diseminación torácica de primario conocido.